Tomografía computada de tórax
Descripción de hallazgos: Árbol tráqueo-bronquial principal permeable. Nódulo de 3 mm en el segmento apical del lóbulo superior derecho (imagen 34) sin cambios respecto a estudio previo. No se observa nuevos nódulos ni focos de condensación. Superficies pleurales y pericardio sin alteraciones. Corazón de tamaño normal. Grandes vasos mediastínicos de trayecto y calibre habitual. No se observa linfonodos hiliares ni mediastínicos mayores a 10 mm. Esqueleto torácico sin lesiones destructivas. Catéter de quimioterapia subcutáneo en pectoral izquierdo, con extremo distal en vena cava superior.
Impresión: Pequeño nódulo en el lóbulo superior derecho estable con respecto a estudios previos.